Informe de TC de tórax

Antecedentes clínicos:
Neoplasia células pequeñas. Se compara con tomografía del 5 de julio de 2018.

Descripción de hallazgos:
La masa pulmonar apical derecha ha aumentado de tamaño, medía 51 mm y mide 70 mm en este control y se extiende al mediastino posterior. Es más evidente el compromiso óseo de cuerpos vertebrales y costal derecho adyacente. También ha aumentado de tamaño la masa del lóbulo inferior izquierdo, medía 39 mm y mide 41 mm. Aumento de tamaño de un nódulo del lóbulo superior derecho que medía 3 mm mide 7 mm en este control. Enfisema pulmonar sin cambios. No se han agregado focos de condensación. Grandes vasos mediastínicos y corazón sin variaciones. Vía venosa en vena cava superior. El compromiso mediastínico subcarinal y rodeando los bronquios principales similar al estudio anterior. Nódulo tiroideo izquierdo sin cambios.

Impresión:
Aumento de tamaño de las masas pulmonares del lóbulo superior derecho e inferior izquierdo, en particular de la primera. Compromiso mediastínico sin variaciones significativas.